TOMOGRAFÍA COMPUTADA DE TÓRAX
DESCRIPCIÓN DE HALLAZGOS: Adecuado contraste de arteria pulmonar y ramas segmentarias. No se observan defectos de llene sugerentes de trombos. Arteria pulmonar aumentada de calibre, mide 32 mm a nivel del tronco. Cámaras cardiacas de tamaño conservado, sin desviación de septo y con relación VD/VI menor a 1. Aumento de grosor de las paredes del ventrículo izquierdo, mide 18 mm a nivel septal. Electrodos de marcapasos en aurícula y ventrículo derechos. Calcificaciones en arterias coronarias. Moderado derrame pericárdico. Aorta de calibre normal, con placas de ateroma parcialmente calcificadas parietales. Árbol tráqueo-bronquial principal permeable, con desviación de la tráquea a izquierda, con leve estenosis. Pulmones sin imágenes de condensación. Bandas atelectásicas bibasales. No se observa derrame pleural. No se observa linfonodos mediastínicos aumentados de tamaño. Gran nódulo tiroídeo derecho intratoracico, que mide aproximadamente 6 cm, que contacta la tráquea.
IMPRESIÓN: Examen sin evidencias de tromboembolismo pulmonar. Aumento de calibre de la arteria pulmonar. Hipertrofia ventricular izquierda. Moderado derrame pericárdico. Bocio, con gran nódulo tiroideo endotorácico.